Informe de TC de tórax

Hallazgos:
Se logra adecuado contraste a nivel de arteria pulmonar y ramas segmentarias. No se observan defectos de llene sugerentes de trombos. Arteria pulmonar a nivel de la bifurcación de calibre normal, con diámetro de 22 mm. Resto de grandes vasos mediastínicos de trayecto y calibre normal. Cámaras cardiacas de tamaño normal, sin desviación de septo y con relación VD/VI menor a 1. Linfonodo paratraqueal inferior derecho de 11 mm de diámetro en el eje menor. Linfonodos hiliares derechos aumentados de tamaño, miden hasta 12 mm en el eje menor. Árbol tráqueo-bronquial principal permeable. Pulmones bien insuflados, sin imágenes nódulos mayores de 4 mm. Foco de condensación de los segmentos basales posterior, lateral y anterior del lóbulo inferior derecho. No se observa derrame pleural.

Impresión:
Examen sin evidencia de tromboembolismo pulmonar. Foco de condensación del lóbulo inferior derecho. Adenopatías hiliares derechas y mediastínicas.